Informe de TC de tórax
Hallazgos: Dolor torácico costal bajo izquierdo, pectus excavatum operado. Hallazgos. Vía aérea principal permeable. No se observa focos de condensación ni nódulos pulmonares, tampoco derrame pleural. Grandes vasos mediastínicos de calibre normal. Corazón de tamaño normal, no se observa derrame pericárdico. No se identifican adenopatías. Costilla cervical izquierda, como variante anatómica. Secuela de fractura de la unión de los tercios medio y superior del cuerpo del esternón y secuelas de fracturas de cartílagos costales anteriores bajos bilaterales y de las uniones costo-condrales bajas a izquierda, con luxación de las uniones costocondrales, hallazgos concordantes con cambios quirúrgicos según antecedente clínico.